TC de tórax
Hallazgos: Vía aérea principal permeable. Leve engrosamiento de las paredes bronquiales bilateral. Extensos focos de relleno alveolar y vidrio esmerilado asociado a engrosamiento septal, que comprometen los segmentos apical y posterior del lóbulo superior derecho y casi la totalidad del lóbulo inferior izquierdo. No se observa derrame pleural. Grandes vasos mediastínicos de calibre conservado. Corazón de tamaño normal. Calcificaciones coronarias. Linfonodos mediastínicos de hasta 11 mm paratraqueales inferiores derechos y subcarinales. Esqueleto torácico sin lesiones destructivas.
Impresión: Hallazgos compatibles con neumonía bilateral. Linfonodos mediastínicos levemente aumentados de tamaño. Ateromatosis coronaria.